Hallazgos:
Árbol tráqueo-bronquial principal permeable. Grandes vasos mediastínicos de trayecto y calibre normal. Calcificaciones parietales a nivel aórtico y en el origen de la subclavia derecha. Pequeña atelectasia subsegmentaria lineal basal izquierda. No se observa derrame pleural. No se observa linfonodos mediastínicos aumentados de tamaño. Corazón de tamaño normal. Pequeña hernia hiatal por deslizamiento. Fracturas antiguas a nivel de los arcos posteriores de la 3º,4º y 9º costillas. Espondilosis.

Impresión:
Pequeña atelectasia subsegmentaria lineal basal izquierda. Pequeña hernia hiatal por deslizamiento. Ateromatosis aórtica y de subclavia derecha.